Informe de TC de tórax

Hallazgos:
Vía aérea central permeable. Pulmones adecuadamente insuflados, no se demostró imagen de condensación. Las opacidades en vidrio esmerilado de los lóbulos superiores han disminuido significativamente, opacidades residuales menores de 7 mm en lóbulo superior derecho (imagen 24) y en lóbulo superior izquierdo (imagen 24). Corazón y vasos mediastínicos de calibre, y trayecto normales. No observo adenopatías mediastínicas. Reservorio subcutáneo en pared torácica superior derecha con extremo de catéter en la vena cava superior. No hay derrame pleural ni pericárdico.

Impresión:
Sin evidencia de diseminación torácica. Disminución de opacidades en vidrio esmerilado de lóbulos superiores, pequeña opacidad residuales de naturaleza indeterminada.